DESCRIPCIÓN DE HALLAZGOS: Tráquea y bronquios principales permeables. No observo opacidad pulmonar patológica. Timo de tamaño normal para la edad. Corazón y estructuras vasculares del mediastino de calibre y trayecto normal. No hay adenopatías mediastínicas axilares ni supraclaviculares. No hay derrame pleural ni pericárdico. En ventana ósea no se encontró evidencia de una fractura.
IMPRESIÓN: Examen sin hallazgos de carácter patológico.